Tomografía computada de tórax
Hallazgos: Examen técnicamente adecuado, con buena opacificación de la arteria pulmonar y sus ramas. Defecto de llene compatible con tromboembolismo pulmonar en la rama arterial para el segmento anterior del LSD, en la rama para el segmento medial del LM, y posiblemente para rama segmentaria para el segmento basal posterior del LII Tronco de la arteria pulmonar de 29 mm de diámetro. Cámaras cardiacas de tamaño conservado, con relación VD/VI mayor a 1. Restantes grandes vasos mediastínicos sin alteraciones. Ateromatosis aórtica y coronaria calcificadas. No se observan linfonodos mediastínicos aumentados de tamaño. Superficies pleurales y pericardio sin alteraciones. Árbol traqueo-bronquial principal permeable. Pulmones adecuadamente insuflados, sin imágenes de condensación. Pequeño nódulo de 3 mm (imagen 49) en el LSI. Esqueleto torácico sin lesiones. Ascenso del fondo gástrico al mediastino posterior.
Impresión: Tromboembolismo pulmonar segmentario para ramas del segmento anterior del LSD, segmento medial del LM y segmento basal posterior del LII, asociado a signos de sobrecarga del ventrículo derecho. Ateromatosis aórtica y coronaria calcificadas. Pequeño nódulo de 3 mm en el LSI. Hernia hiatal. NOTA: Se avisa a enfermero de sala, [NOMBRE], el diagnóstico de TEP.